Informe de TC de tórax

Descripción de hallazgos:
Vía aérea principal permeables. Escasas secreciones traqueales. Algunos nódulos pulmonares bilaterales de hasta 6 mm en el segmento basal lateral del lóbulo inferior derecho (imagen 162). Mínimo enfisema paraseptal y trazas de enfisema centrolobulillar. No se observa focos de condensación ni derrame pleural, tampoco signos de enfermedad intersticial. Corazón aumentado de tamaño a expensas del atrio izquierdo. Calcificaciones de las arterias coronarias. No se observa derrame pericárdico. Grandes vasos mediastínicos del trayecto y calibre normal. Extensas calcificaciones parietales de la aorta. No se observan linfonodos aumentados de tamaño. Esqueleto torácico sin lesiones traumáticas ni destructivas. Pequeña hernia hiatal por deslizamiento.

Impresión:
Pequeños nódulos sólidos pulmonares menores de 6 mm, se sugiere control en 12 meses. Ateromatosis aortocoronaria. Pequeña hernia hiatal. Mínimo enfisema pulmonar. Dilatación auricular izquierda.